Tomografía computada de tórax
Descripción de hallazgos: Vía aérea central principal permeable. No identifico focos de condensación ni nódulos pulmonares sospechosos. Pequeña opacidad nodular poligonal en lóbulo medio, con aspecto de linfonodo intrapulmonar. Corazón de tamaño normal. Superficies pleurales y pericardio sin alteraciones. Grandes vasos mediastínicos de calibre normal. No identifico adenopatías mediastínicas. Esqueleto torácico sin lesiones destructivas. Aumento de tamaño de la glándula tiroides. Cambios postquirúrgicos de gastro-yeyuno anastomosis
Impresión: Estudio torácico sin hallazgos patológicos significativos. Bocio.